Tomografía computada de tórax
Hallazgos: Adecuada opacificación de la arteria pulmonar y sus ramas, sin observarse defectos de llene sugerentes de trombos. El tronco de la arteria pulmonar mide 3,3 cm. Corazón aumentado levemente de tamaño, con relación VD/VI menor a 1. Aorta de calibre normal, con algunas placas calcificadas en su pared. Calcificaciones en el anillo valvular mitral y tenues en la arteria coronaria izquierda Árbol tráqueo-bronquial principal permeable. Pulmones bien insuflados, sin sombras de condensación ni nódulos. No se observa derrame pleural. No se observa linfonodos mediastínicos aumentados de tamaño.
Impresión diagnóstica: Examen negativo para TEP. Ateromatosis calcica aortica y de arterias coronarias.